HALLAZGOS:
Cánula de traqueostomía con balón, bien posicionada, con su extremo distal a aproximadamente 3 cm de la carina. No se observa ocupación del lumen de la tráquea ni los bronquios principales. El parénquima pulmonar aparece hipoinsuflado, con focos periféricos de relleno alveolar en ambos lóbulos inferiores, y cierto grado de la densidad en “vidrio esmerilado” difuso, que en parte puede ser explicado por la hipoinsuflación. Existe pequeños espacios quísticos inferiores a 10 mm que predominan en el lóbulo superior derecho, pueden corresponder a neumatoceles o bien a enfisema. Derrame pleural de leve cuantía bilateral. Estructuras vasculares mediastínicas de aspecto normal. Corazón de tamaño normal. No observo alteraciones pericárdicas. Sonda enteral cursando por esófago torácico con extremo distal a nivel abdominal. No observo neumotórax.